Tomografía computada de tórax
Descripción de hallazgos: Árbol traqueo-bronquial principal permeable. Atelectasia segmentaria basal antero-medial izquierda. Nódulo alargado de 4 mm en el segmento superior del LID (imagen 133), adyacente a la cisura, posiblemente linfonodo intrapulmonar, sin cambios. No han aparecido nuevos nódulos. Derrame pleural laminar izquierdo. Corazón de tamaño normal. Grandes vasos mediastínicos de trayecto y calibre normales. No se observa linfonodos mediastínicos aumentados de tamaño. Esqueleto torácico sin lesiones traumáticas ni destructivas. Reservorio de quimioterapia en el espesor del tejido celular subcutáneo en región pectoral superior derecha, con extremo distal de su catéter en aurícula derecha. Signos de esófago - entero anastomosis.
Impresión: Sin evidencia de diseminación secundaria. Derrame pleural laminar izquierdo, posiblemente residual postquirúrgico. Atelectasia basal anteromedial del lóbulo inferior izquierdo.